Hallazgos: Vía aérea central permeable. Pulmones bien insuflados, presentan alteración difusa de la arquitectura caracterizada por opacidades reticulares finas, algunos quistes subpleurales, bronquiectasias por tracción y vidrio esmerilado concordante, sin panal. Nódulo de 5 mm del lóbulo inferior izquierdo (imagen 147). No hay derrame pleural ni pericárdico. Corazón y vasos mediastínicos de calibre y trayecto normal, moderada calcificación de la aorta y las coronarias. Adenopatía paratraqueal inferior derecha de 12 mm con hilio adiposo conservado. Algunos ganglios calcificados en mediastino sub aórtico.
Impresión: Enfermedad pulmonar difusa fibrosa de patrón indeterminado para UIP. Ateromatosis aórtica y coronaria. Nódulo pulmonar de naturaleza indeterminada.